Tomografía computada de tórax

Hallazgos:
Tráquea y bronquios principales permeables. Vasos mediastínicos de trayecto y calibre conservado. Tronco arterial pulmonar de 22 mm. Calcificaciones parietales en arco y aorta descendente y en arterias coronarias. No se observa imágenes de condensación ni nódulos de aspecto sospechoso. Cambios postquirúrgicos pleuropulmonares basales derechos. No se observa derrame pleural. No se observa linfonodos mediastínicos aumentados de tamaño. Corazón de tamaño normal. No se observa derrame pericárdico. Esqueleto torácico sin lesiones destructivas. Cambios de aspecto secuelar en relación a la cuarta costilla derecha. Calcificaciones puntiformes en regiones mamarias. Nódulos hipodensos hepáticos y renales, de aspecto quístico.

Impresión:
Ateromatosis cálcica aortocoronaria.